TC DE TÓRAX

DESCRIPCIÓN DE HALLAZGOS:
Árbol traqueo-bronquial permeable. Leve engrosamiento de los bronquios segmentarios y subsegmentarios, con algunas impactaciones mucosas. Foco de condensación y vidrio esmerilado periférico en segmento apical del lóbulo superior derecho compatible con imagen visualizada en examen previo (Rx tórax 23/08/2017). Focos de vidrio esmerilado parcheados, de distribución periférica, asimétrica y bilateral, que compromete los lóbulos inferiores, lóbulo medio y el segmento posterior del lóbulo superior derecho. Nódulos calcificados en lóbulos inferiores, benignos. Nódulo en vidrio esmerilado de 5 mm en el segmento lingular superior (imagen 143). Fino retículo subpleural en lóbulo medio y lóbulo inferior derecho. Espacio pleurales y pericárdico sin alteraciones. Corazón de tamaño normal. Calcificaciones en arterias coronarias. Grandes vasos mediastínicos de trayecto y calibre normales. Calcificaciones en las paredes aorticas. No se observan linfonodos mediastínicos mayores de 10 mm. Linfonodo hiliar derecho de 10 mm. Esqueleto óseo sin lesiones traumáticas ni infiltrativas. Hernia de Bochdalek bilateral mayor a izquierda, con contenido adiposo. Pequeña hernia hiatal. Quiste renal derecho y pequeños quistes parapiélicos renales izquierdos.

IMPRESIÓN:
Foco de condensación y vidrio esmerilado superior derecho y focos de vidrio esmerilado bilaterales, de aspecto inflamatorio - infeccioso. Se sugiere controlar. Ateromatosis aortocoronaria. Hernia hiatal.